TC de tórax

Descripción de hallazgos:
Vía área principal permeable. Pequeño traqueocele posterolateral superior derecho. La opacidad nodular focal descrita previamente en el lóbulo inferior derecho ha disminuido de tamaño, actualmente presenta baja densidad y se asocia a la aparición de derrame pleural laminar ipsilateral. Nódulos pulmonares bilaterales menores a 3 mm, sin cambios Atelectasias subsegmentarias en lóbulos inferiores. Grandes vasos mediastínicos sin cambios. Corazón de tamaño conservado. Leve cantidad de líquido pericárdico. Linfonodos mediastínicos de tamaño normal. Fractura de 5to arco costal anterior izquierdo de aspecto antiguo. Pequeña hernia hiatal por deslizamiento.

Impresión diagnóstica:
Control de opacidad nodular focal basal derecha, de menor tamaño que en examen previo, asociada a aparición de derrame pleural laminar derecho. Por su evolución, posiblemente corresponda a lesión inflamatoria o a pequeño infarto pulmonar en evolución. Pequeños nódulos pulmonares bilaterales, de naturaleza indeterminada, sin cambios. Leve dilatación de la aorta ascendente, sin cambios.